Informe de TC de tórax

Descripción de hallazgos:
Vía aérea principal permeable. No se observa focos de condensación. Persisten dos pequeños nódulos de 3 mm en el lóbulo medio, sin cambios. No han aparecido otros nódulos. Superficie pleural lisa, sin derrame. Grandes vasos mediastínicos permeables y de calibre conservado. Corazón de tamaño normal, no se observa derrame pericárdico. No se observa adenopatías mediastínicas. No se observa lesiones óseas destructivas.

Impresión:
Pequeños nódulos pulmonares del lóbulo medio, sin cambios.